Tomografía computada de tórax
Hallazgos: En la región cervical se observa una masa por detrás de la tráquea. El árbol tráqueo bronquial intratorácico se observa permeable, existiendo moderada cantidad de secreciones al interior del lumen del bronquio principal derecho. En el segmento superior del lóbulo inferior izquierdo se observa un nódulo de 2 mm. Hay una opacidad plana subpleural en la cisura menor a derecha, no conformando un nódulo propiamente tal. No observo derrame pleural. No observo neumotórax. En el mediastino no se demostró adenopatías. Grandes vasos mediastínicos de calibre normal. Corazón de tamaño normal. No observo derrame pericárdico.
Impresión: Pequeño nódulo pulmonar del lóbulo inferior izquierdo.